Antecedentes clínicos:
Cáncer de cérvix. No se cuenta con exámenes previos.

Hallazgos:
Vía aérea principal permeable. No se observa focos de condensación. Nódulos pulmonares subpleurales poligonal bilaterales, el mayor en el lóbulo superior derecho, de 6 mm, con aspecto de linfonodos intrapulmonares. Nódulo pulmonar sólido en la língula de 6 mm (imagen 106). Superficie pleural lisa, sin derrame. Grandes vasos mediastínicos permeables y de calibre normal. Corazón de tamaño normal, no se observa derrame pericárdico. Linfonodos mediastínicos e hiliares normales. Prótesis mamarias bilaterales. Sin lesiones óseas de carácter agresivo.

Impresión:
Pequeño nódulo pulmonar lingular de naturaleza indeterminada.